Informe de TC de tórax
Hallazgos: Árbol traqueobronquial principal permeable. Divertículo traqueal posterolateral derecho. Pequeños focos de relleno alveolar y vidrio esmerilado periféricos en el segmento lateral del lóbulo medio y lóbulos inferiores. Tenue foco de vidrio esmerilado peribroncovascular en el segmento apicoposterior de lóbulo superior izquierdo. Nódulo subpleural, de bordes bien definidos, de 5 mm, en el segmento basal anteromedial del lóbulo inferior izquierdo, con aspecto de linfonodo intrapulmonar. No se observa nódulos de morfología sospechosa. Superficies pleurales y pericárdica sin alteraciones. Corazón de tamaño normal. Grandes vasos mediastínicos de trayecto y calibre normales. Ateromatosis aórtica. El tronco de la arteria pulmonar de calibre en rango límite superior, mide 30 mm. No se observa linfonodos mediastínicos aumentados de tamaño. Linfonodo hiliar derecho de 11 mm. Leve dilatación esofágica con contenido líquido - aéreo. Esqueleto torácico sin lesiones agresivas. Espondilosis y osteocondrosis dorsal.
Impresión diagnóstica: Pequeños focos de condensación y vidrio esmerilado y lóbulos inferiores, de aspecto inflamatorio. Como diagnóstico diferencial, pudieran ser manifestación de neumonía organizada en contexto de mesenquimopatía. Adenopatía hiliar derecha. Leve dilatación esofágica. Ateromatosis aórtica.